Tomografía computada de tórax

Descripción de hallazgos:
Árbol traqueo bronquial principal permeable. No se observa focos de condensación ni nódulos sospechosos. Atelectasias bibasales. Superficies pleurales y pericardio sin alteraciones. Corazón de tamaño normal. Ateromatosis cálcica de arterias coronarias. Tronco de la arteria pulmonar de calibre normal, mide 27 mm. Elongación de la aorta y troncos supraaórticos, con calcificaciones parietales. No se observa masas ni adenopatías mediastínicas. Esqueleto torácico sin lesiones traumáticas ni destructivas. Hernias diafragmáticas posteriores bilaterales, de contenido adiposo.

Impresión:
Ateromatosis aortocoronaria y troncos supraaórticos.